Tomografía computada de tórax

Descripción de hallazgos:
Examen técnicamente adecuado, con buena opacificación de la arteria pulmonar. No se observan defectos de llene en el árbol arterial pulmonar compatibles con trombos. Tronco de la arteria pulmonar de 29 mm de diámetro. Adecuada relación VD/VI < 1. Compresión del VD por ascenso del hemidiafragma. Ateromatosis cálcica de vasos coronarios. Grandes vasos mediastínicos permeables, elongados y con placas ateromatosas en aorta y vasos supraaórticos. Arterias bronquiales bilaterales dilatadas, que nacen del arco y aorta descendente. Adenopatías hiliares bilaterales de 11mm. No se observan otros linfonodos mediastínicos aumentados de tamaño. Calcificaciones de linfonodos hiliares izquierdos y subcarinales. No se observa derrame pleural significativo. Pericardio sin alteraciones. Vía aérea principal permeable, con dilatación traqueal. Disminución de volumen de ambos campos pulmonares, con ascenso del hemidiafragma derecho. Bronquiectasias cilíndricas y varicosas, bronquiolectasias y retículo subpleural bilateral de distribución predominante periférica y de predominio basal, algo mayor a derecha. Pequeños focos de relleno en segmento superior del LII. No se observa panal. Atelectasias subsegmentarias bilaterales. Bandas parenquimatosas en segmento apical del lóbulo superior izquierdo con algunas calcificaciones y engrosamientos pleurales apicales bilaterales, posiblemente cicatriciales No se observa nódulos sospechosos mayores de 6 mm. No se identifica lesiones óseas agresivas. Fracturas con acuñamiento anterior de 2 cuerpos vertebrales dorsales. Hígado con granulomas calcificados de hasta 7 mm. Divertículo duodenal en la segunda porción. Pequeña hernia hiatal por deslizamiento. Esófago distal y estómago con contenido denso endoluminal, a correlacionar con antecedentes.

Impresión:
Examen sin evidencia de tromboembolismo pulmonar. Enfermedad pulmonar intersticial difusa con elementos de fibrosis, con patrón de probable UIP. Discretos focos de relleno alveolar en LII, que pudieran ser por patología de base. Parece menos probable un proceso inflamatorio-infeccioso agregado. Traqueomegalia. Ateromatosis aortocoronaria y de vasos supraaórticos. Ascenso del hemidiafragma derecho. Dilataciones de arterias bronquiales.